TC de tórax

Hallazgos:
Árbol tráqueo-bronquial principal permeable. Grandes vasos mediastínicos de trayecto y calibre normal, permeables. No se observan imágenes de condensación. Pequeños nódulos pulmonares sólidos de 2 mm en el segmento anterior del lóbulo superior derecho (imagen 148), de 6 mm en el segmento lateral del lóbulo medio (imagen 185) y de 3 mm subpleurales en la língula (imágenes 161 y 195). Estos nódulos no presentan variaciones, y no se observa nuevo nódulos. No se observa linfonodos mediastínicos mayores de 10 mm. No se observa derrame pleural. Corazón de tamaño normal. Esqueleto torácico sin lesiones destructivas ni traumaticas. Reservorio de quimioterapia en pectoral izquierdo, con extremo distal de catéter insinuado en aurícula derecha.

Impresión:
Pequeños nódulos pulmonares bilaterales, de naturaleza indeterminada, estables.